Informe de TC de tórax

Hallazgos:
Árbol tráqueo-bronquial principal permeable. Grandes vasos mediastínicos de trayecto y calibre normal. Placas de ateroma calcificadas en el arco aórtico y en las arterias coronarias. Opacidades en bandas de aspecto atelectásico en ambas bases pulmonares. Derrame pleural bibasal de leve cuantía, asociado a atelectasias pasivas adyacentes. No se aprecian nódulos pulmonares sospechosos. Pequeños focos de opacidades en vidrio esmerilado perilobulillares en el lóbulo inferior derecho. Pequeño foco de condensación en el segmento lingular inferior. Linfonodos mediastínicos de 14 mm paratraqueal inferior izquierdo y de 11 mm subcarinal. Corazón de tamaño normal. Linfonodo de 15 mm en la región axilar derecha. Lesión lítica de 6 mm en el cuerpo de la primer vértebra dorsal, de aspecto no agresivo.

Impresión:
Pequeño foco de condensación lingular. Opacidades en vidrio esmerilado perilobulillares en la base pulmonare derecha. Considerar origen infeccioso como primera posibilidad. Linfonodos mediastínicos aumentados de tamaño. Derrame pleural bilateral de leve cuantía asociado a atelectasias pasivas adyacentes. Ateromatosis aórtica y coronaria.